Hallazgos: Vía aérea central permeable. Ha disminuido el derrame pleural bilateral, actualmente leve a izquierda y laminar a derecha. Pequeño lóculo en cavidad pleural izquierda de 11 mm de espesor. Persistencia de focos de condensación-atelectasia en lóbulos inferiores con algunas opacidades en vidrio esmerilado adyacentes. Leve disminución de los focos de vidrio esmerilado en lóbulos superiores, aunque algunos muestran leve mayor densidad, p.ej. en el segmento anterior del lóbulo superior izquierdo. Disminución de volumen y banda parenquimatosa en lóbulo medio de aspecto atelectásico. Neumotórax bilateral leve. Dos drenajes pleurales tipo pigtail, con extremos en bases pulmonares. Corazón de tamaño normal, sin derrame pericárdico. Grandes vasos mediastínicos de calibre normal. Catéter venoso central de inserción periférica derecho con extremo distal en vena cava superior. No han aparecido adenopatías mediastínicas ni axilares. Persisten similares las múltiples colecciones de la pared torácica con realce periférico, la de mayor tamaño en el plano subcutáneo y superficial al pectoral mayor derecho de 68 x 30 mm. Edema difuso persistente y aparición de enfisema de partes blandas en la pared torácica a derecha. Ginecomastia bilateral. Resto sin variaciones.
Impresión diagnóstica: Neumonía multifocal con persistencia del compromiso pulmonar de predominio en lóbulos inferiores y de leve menor extensión en lóbulos superiores. Disminución del derrame pleural bilateral. Neumotórax bilateral leve. Múltiples colecciones de la pared torácica y con edema difuso. Se ha agregado enfisema en la pared torácica derecha.